Descripción de hallazgos: Adecuado contraste de arteria pulmonar y ramas principales. No se observa defectos de llenes sugerentes de trombos. El tronco de la arteria pulmonar se observa de calibre en rangos normales (28-29 mm). Cámaras cardíacas de tamaño conservado, con relación ventrículo derecho-ventrículo izquierdo menor de 1. Prótesis valvulares mitral y tricuspídea. Aorta permeable y de calibre conservado. Linfonodo cervical inferior izquierdo de 10 mm. Pulmones adecuadamente insuflados, sin imágenes de condensación. Nódulo pulmonar sólido de 7 mm. en el segmento basal lateral del lóbulo inferior derecho. No se observa derrame pleural ni neumotórax. Vía aérea central permeable. Suturas metálicas de esternotomía continuas. Electrodos epipericárdicos.
Impresión: Examen sin evidencias de tromboembolismo pulmonar. Nódulo sólido pulmonar derecho de naturaleza indeterminada.